Antecedentes:
Neumonía necrotizante. Aspergilosis invasiva. Control. Se compara con tomografía del 13 de abril.

Descripción de hallazgos:
Ha aumentado la extensión de las condensaciones pulmonares bilaterales especialmente en las regiones superiores y se ha agregado un moderado vidrio esmerilado adyacente a las condensaciones. Una condensación del lóbulo superior derecho presenta una pequeña excavación de 9,4 mm y también se observa una pequeña excavación en forma de semiluna en la condensación del segmento superior del lóbulo inferior izquierdo, que presentaba signos de necrosis en el estudio previo con contraste. Engrosamiento de septos interlobulillares en pulmón izquierdo secundario a las condensaciones. Derrame pleural marginal izquierdo que no estaba presente en el estudio previo. Vía venosa en vena cava superior. Disminución de calibre de del tronco venoso braquiocefálico y la vena yugular derecha. Corazón y grandes vasos sin cambios. Derrame pericárdico, leve, que no era evidente en estudio anterior. Linfonodos mediastínicos levemente aumento e hiliares levemente aumentados de tamaño, impresionan sin cambios. Estructura ósea sin lesiones.

Impresión:
Aumento de compromiso alveolar bilateral al comparar con estudio anterior. Leve derrame pleural izquierdo y pericárdico.